TOMOGRAFÍA COMPUTADA DE TÓRAX
HALLAZGOS: Árbol traqueo-bronquial principal permeable. Pulmones adecuadamente insuflados, sin imágenes de condensación ni nódulos sospechosos. Leve enfisema centrolobulillar bilateral. Superficies pleurales y pericardio sin alteraciones. Corazón de tamaño normal. Grandes vasos mediastínicos de trayecto y calibre normales. Calcificaciones marginales en vasos supraaórticos. No se observa linfonodos mediastínicos aumentados de tamaño. Algunos linfonodos cervicales inferiores izquierdos de hasta 10 mm. Esqueleto torácico sin lesiones traumáticas ni infiltrativas evidentes. Pequeños nódulos tiroideos de hasta 3 mm bilaterales. Pequeña hernia hiatal por deslizamiento.
IMPRESIÓN: Leve enfisema pulmonar. Hernia hiatal. Pequeños nódulos tiroideos.